TOMOGRAFÍA COMPUTADA DE TÓRAX

DESCRIPCIÓN DE HALLAZGOS:
Se logra adecuado contraste a nivel de arteria pulmonar y sus ramas segmentarias. No se identifican defectos de llene endoluminales compatibles con trombos. Arteria pulmonar de calibre normal, mide hasta 24 mm de diámetro máximo. La relación ventrículo derecho - ventrículo izquierdo es menor a 1 y no se observa desviación del tabique interventricular hacia la izquierda. Aorta toráxica, troncos arteriales supra aorticos de calibre normales y permeables. Corazón de tamaño normal, sin derrame pericardico. Árbol tráqueo-bronquial principal de calibre normal y permeable. Pulmones bien insuflados. En lóbulo inferior derecho se observa foco de condensación, que compromete los segmentos superior, lateral y posterior principalmente, asociado a áreas de vidrio esmerilado y leve derrame pleural marginal ipsilateral. Linfonodos mediastínicos aumentados en numero. Adenopatias subcarinales de hasta 2 cm

IMPRESIÓN DIAGNÓSTICA:
Examen negativo para tromboembolismo pulmonar actual. Condensación basal derecho compatible con foco neumónico asociado a leve derrame pleural marginal ipsilateral Adenopatias mediastinicas que pueden estar en contexto inflamatorio infeccioso.